Informe de TC de tórax

Antecedentes: Protocolo preoperatorio, estenosis aórtica severa. Hallazgos puntos Vía aérea principal permeable. Bronquiectasias en el segmento anterior del lóbulo superior derecho y la língula. Moderado enfisema pulmonar de predominio centrolobulillar. No se observa focos de condensación ni nódulos pulmonares sospechosos. No se identifica derrame pleural. Grandes vasos mediastínicos de calibre conservado. Severa esclerosis de la válvula aórtica. Extensas calcificaciones parietales aórticas, que comprometen la raíz , la aorta ascendente, el arco y aorta descendente. Corazón de tamaño normal. Calcificaciones coronarias. No se observa derrame pericárdico. No se identifica adenopatías mediastínicas. Esqueleto torácico sin lesiones infiltrativas.

Impresión diagnóstica:
Moderado enfisema pulmonar. Bronquiectasias bilaterales. Ateromatosis aortocoronaria. Signos de valvulopatía aórtica.